TC de tórax

Hallazgos:
Tráquea y bronquios principales permeables. Tenue opacidad en vidrio esmerilado apical derecha, que puede estar dada por hipoinsuflación pulmonar. No se observa imágenes de condensación ni nódulos pulmonares sospechosos. Superficies pleurales y pericardio sin alteraciones. Grandes vasos mediastínicos de calibre y trayecto normal. Corazón de tamaño normal. Leve cantidad de líquido pericárdico. No se observan linfonodos mediastínicos aumentados de tamaño. No se observan lesiones óseas destructivas en esqueleto torácico. Hemangioma en cuerpo vertebral de T7. Hernia hiatal por deslizamiento.

Impresión:
Examen sin evidencias de compromiso torácico de primario conocido.